TC DE TÓRAX

HALLAZGOS:
Árbol traqueo-bronquial principal permeable. Pulmones adecuadamente insuflados. Área de vidrio esmerilado y engrosamiento septal inter e intralobulillar en el segmento apical del lóbulo superior derecho. No se observa nódulos mayores a 6 mm. No se observa derrame pleural ni pericárdico. Corazón de tamaño normal. Con extremo de electrodo de marcapasos en ventrículo y aurícula derechos. Grandes vasos mediastínicos de trayecto y calibre normales. Discreta ateromatosis aórtica. Adenopatías paratraqueales superiores derechas de hasta 11 mm. Marcapaso en región pectoral izquierda. Espondilosis dorsal.

IMPRESIÓN DIAGNÓSTICA:
Opacidad apical derecha de probable origen infeccioso Adenopatías mediastínicas Espondilosis dorsal. Ateromatosis aórtica.